TC de tórax

Descripción de hallazgos:
Árbol tráqueo-bronquial principal permeable. Grandes vasos mediastínicos de trayecto y calibre normal. Algunas bronquiectasias cilíndricas en el segmento anterior del LSD, en el segmento medial del lóbulo medio, língula y lóbulos inferiores. En el segmento superior del lóbulo inferior izquierdo se observan bronquiectasias arrosariadas. Una opacidad nodular en vidrio esmerilado de 4 mm ubicada en el segmento apicoposterior del LSI (imagen 130) y 2 predominantemente en vidrio esmerilado en el segmentos basal superior (imagen 158) y basal posterior (imagen 170) del LII, ambos de 4 mm. Nódulo de base cisural derecha de 5 mm. No se identifican focos de condensación. No se identifica derrame pleural ni pericárdico. No se observan adenopatías mediastínicas. Corazón de tamaño normal. Ateromatosis calcificada aórtica, en el origen de los troncos supraaórticos y de arterias coronarias. Tenue nódulo tiroideo derecho. No se observan lesiones óseas torácicas traumáticas ni destructivas.

Impresión diagnóstica:
Bronquiectasias bilaterales. Opacidades pulmonares en vidrio esmerilado. Se sugiere controlar. Ateromatosis aórtica y de arterias coronarias